TOMOGRAFÍA COMPUTADA DE TÓRAX

HALLAZGOS:
Lobectomía de lóbulo inferior derecho, resto del árbol traqueo-bronquial permeable. Nódulo en vidrio esmerilado en segmento anterior del lóbulo superior izquierdo, que mide 5 mm, sin cambios con respecto a estudio previo. No se observan otros nódulos. No observo focos de condensación. Superficies pleurales y pericardio sin alteraciones. Corazón de tamaño normal. Grandes vasos mediastínicos de trayecto y calibre normal. Ateromatosis aórtica leve. No observo linfonodos mediastínicos mayores a 10 mm. Esqueleto torácico sin lesiones óseas traumáticas ni destructivas. Clips quirúrgicos de colecistectomía.

IMPRESIÓN DIAGNÓSTICA:
Control de cáncer pulmonar sin signos de recidiva. Nódulo en vidrio esmerilado sin cambios con respecto a estudio previo. Ateromatosis aórtica leve.